INFORME DE TC DE TÓRAX

DESCRIPCIÓN DE HALLAZGOS:
Árbol traqueo-bronquial principal permeable. Pulmones adecuadamente insuflados. Múltiples focos parcheados de condensaciones y algunas opacidades en vidrio esmerilado con engrosamiento septal asociado en patrón en empedrado, de distribución periférica y en menor medida peribroncovascular, de predominio posterior y basal. Superficies pleurales y pericardio sin alteraciones. Corazón de tamaño normal. Grandes vasos mediastínicos de trayecto y calibre normales. No se observan linfonodos mediastínicos ni axilares levemente aumentados de tamaño. Esqueleto torácico sin lesiones infiltrativas ni traumáticas. Nódulo tiroideo izquierdo hipodenso de 11 mm.

IMPRESIÓN DIAGNÓSTICA:
Hallazgos tomográficos altamente sugerentes de neumonía por COVID-19. Nódulo tiroideo izquierdo.